TC de tórax
Hallazgos: Árbol tráqueo-bronquial principal permeable. Grandes vasos mediastínicos de trayecto y calibre normal. Pulmones bien insuflados, sin imágenes de condensación. Pequeño nódulo sólido de 3 mm en segmento anterior del lóbulo inferior derecho sin cambios respecto a examen previo. No se observa derrame pleural. No se observa linfonodos mediastínicos aumentados de tamaño. Corazón de tamaño normal.
Impresión diagnóstica: Examen sin hallazgos compatibles con enfermedad pulmonar difusa. Pequeño nódulo sólido basal derecho sin cambios respecto a examen previo, probablemente benigno.